Tomografía computada de tórax

Hallazgos:
Vía aérea principal permeable. No se observa condensaciones ni nódulos mayores a 5 mm. No se observa derrame pleural. Superficie pleural lisa. Grandes vasos mediastínicos permeables y de calibre normal. Corazón de tamaño normal. No se observa adenopatías mediastínicas, hiliares ni axilares. Esqueleto torácico sin lesiones destructivas.

Impresión diagnóstica:
Sin evidencia de diseminación secundaria.